Hallazgos: No se observa calcificaciones en el trayecto de las arterias coronarias. Score de calcio de 0 UA. El origen de las arterias coronarias en normal. Corazón de tamaño normal. No se observa derrame pericárdico. Raíz aórtica y tronco pulmonar de calibre normal. Porciones valorables del parénquima pulmonar sin alteraciones.